TC de tórax

Descripción de hallazgos:
Árbol traqueo-bronquial principal permeable. Gran masa en el segmento posterior y parte del apical del lóbulo superior derecho. Presenta realce heterogéneo con el uso del contraste con algunas áreas hipodensas en su interior, hacia lateral impresiona extenderse a la musculatura intercostal entre el 1° y 2°espacio intercostal comprometiendo la segunda costilla, hacia medial amputa el bronquio para el segmento posterior del lóbulo superior derecho y comprime los bronquios para los segmentos apical y anterior, contacta en la pleura mediastínica medial, la pared de la tráquea y el hilio derecho. Esta masa mide 84 x 87 x63 mm. Opacidades en vidrio esmerilado en el segmento anterior y apical del lóbulo superior derecho, y atelectasias subsegmentarias en los segmentos basales posteriores. Múltiples adenopatías mediastínicas bilaterales las de mayor tamaño paratraqueal inferior derecha de 17 mm, también hay adenopatías cervicales y axilares bilaterales. No identifico derrame pleural ni pericárdico. Corazón de tamaño normal. Grandes vasos mediastínicos de trayecto y calibre normales.

Impresión:
Gran masa de aspecto neoplásico del lóbulo superior derecho con aparente extensión a la musculatura intercostal y compromiso del segundo arco costal adyacente. Asociada a múltiples adenopatías mediastínicas bilaterales, axilares y cervicales.